Hallazgos:
Árbol traqueo-bronquial principal permeable. Pequeñas impactaciones mucosas de la vía aérea distal de los lóbulos inferiores. No se observa imágenes de condensación ni nódulos sospechosos. Pequeños nódulos centrolobulillares periféricos en el lóbulo superior derecho. Atelectasia parcial del lóbulo inferior derecho. Cambios postquirúrgicos en el lóbulo superior izquierdo. Derrame pleural bilateral leve, mayor a derecha. No se observa derrame pericárdico. Corazón de tamaño normal. Grandes vasos mediastínicos de trayecto y calibre normales. Ateromatosis de vasos supraaórticos, con estenosis mayor del 50% del origen de la arteria subclavia izquierda. Linfonodo paraesofágico inferior izquierdo levemente aumentado de tamaño hasta 8 mm. Engrosamiento difuso concéntrico del esófago, especialmente en el tercio inferior, con hipercaptación mucosa, asociado a discreto aumento de densidad tejido adiposo adyacente. Fractura de plataforma vertebral superior de T9 y T12 y secuelas de fracturas costales bilaterales.

Impresión:
Derrame pleural bilateral leve, mayor a derecha. Pequeños nódulos centrolobulillares el lóbulo superior derecho, de aspecto inflamatorio. Ateromatosis aórtica y de vasos supraaórticos, con estenosis significativa del origen de la arteria subclavia izquierda. Engrosamiento esofágico difuso, de aspecto inflamatorio. Fractura de cuerpos vertebrales de T9 y T12.